Tomografía computada de tórax

Hallazgos:
Árbol traqueo-bronquial principal permeable. Engrosamiento de paredes bronquiales, mayor en los lóbulos inferiores. Algunas bronquiectasias cilíndricas basales y morfología arrosariada de algunos bronquios. En la regiones inferiores se observa disminución de densidad que sugiere atrapamiento aéreo. Opacidades nodulares centrolobulillares y peribronquiales en el lóbulo inferior derecho y los lóbulos superiores, mayor a derecha. Moderado enfisema, de predominio centrolobulillar y apical bilateral., con bulas de hasta 17 mm. Dudoso engrosamiento de septos, que me impresiona artefactual por movimiento. No se observan nódulos sospechosos mayores de 3 mm. Corazón de tamaño en el límite superior de lo normal. Pericardio sin alteraciones. La aorta ascendente en el límite de la normalidad, mide 40 mm. Dilatación aneurismática focal en la aorta descendente con un diámetro máximo de 33 mm. Arteria pulmonar de calibre conservado. Ateromatosis aórtica. No se observan linfonodos mediastínicos aumentados de tamaño. Cambios degenerativos multisegmentarios de la columna dorsal, con aplastamiento del cuerpo de T8 e hipercifosis dorsal. No se observan lesiones destructivas o infiltrativas.

Impresión diagnóstica:
Bronquiectasias cilíndricas basales y hallazgos sugerentes de obstrucción de la vía aérea distal, especialmente hacia las bases. Signos inflamatorios bronquiales y peribronquiales, concordante con el antecedente de parainfluenza. Enfisema de predominio centrolobulillar, moderado. Leve dilatación de aorta ascendente y aneurisma sacular pequeño en aorta descendente